Hallazgos: El árbol tráqueo bronquial principal se observa permeable. No se observa linfonodos mediastínicos aumentados de tamaño. Las estructuras vasculares mediastínicas no presentan alteraciones. Cámaras cardiacas de tamaño normal. No se observa derrame pericárdico. No se observa derrame pleural. Insuflación pulmonar adecuada. Nódulo de 2,6 mm de diámetro en el segmento superior del lóbulo inferior derecho. Nódulo de 3 mm de diámetro en el segmento basal y lateral y del lóbulo inferior izquierdo. Nódulo calcificado de 2,5 mm de diámetro en el segmento basal lateral del lóbulo inferior derecho.
Impresión diagnóstica: Pequeños nódulos pulmonares de naturaleza indeterminada.